Informe de TC de tórax

Hallazgos:
Árbol traqueo-bronquial principal permeable. Escasas secreciones en tráquea. Focos de relleno alveolar en el segmento posterior del lóbulo superior derecho, en los segmentos superior y basal posterior del lóbulo inferior derecho y en los segmentos superior y basal posterior y basal lateral del lóbulo inferior izquierdo, asociado a áreas de atenuación en vidrio esmerilado adyacentes. Se identifican también áreas de atenuación en vidrio esmerilado en el lóbulo superior izquierdo y en menor medida en lóbulo medio Atelectasias subsegmentarias bibasales. Superficies pleurales y pericardio sin alteraciones. Corazón de tamaño normal. Grandes vasos mediastínicos de trayecto y calibre normales. No se observan linfonodos mediastínicos aumentados de tamaño. Linfonodos hiliares bilaterales de hasta 9 mm. Esqueleto torácico sin lesiones traumáticas ni infiltrativas evidentes.

Impresión diagnóstica:
Focos de condensación y áreas de atenuación en vidrio esmerilado bilaterales, compatible con neumonía multifocal.